Informe de TC de tórax

Hallazgos:
El árbol traque bronquial principal se observa permeable. Las estructuras vasculares mediastínicas no presentan alteraciones. Cámaras cardíacas de tamaño normal. No se observa linfonodos mediastínicos aumentados de tamaño. En el segmento medial del lóbulo medio se identifica un nódulo de 4.5 mm de diámetro.

Impresión:
Pequeño nódulo pulmonar de naturaleza indeterminada.